INFORME DE TC DE TÓRAX
HALLAZGOS: El árbol traqueobronquial principal se observa permeable. Las estructuras vasculares mediastínicas no presentan alteraciones. Pequeños linfonodos paratraqueales e hiiares derechos calcificados. Bandas densas en el lóbulo medio, língula y ambos lóbulos inferiores.con aspecto de lesiones cicatriciales. No se observan nódulos pulmonares. La glándula tiroidea se observa aumentada de volumen, con algunas densidades nodulares en su espesor, la de mayor tamaño de aproximadamente 15 mm en el lóbulo izquierdo.